TC DE TÓRAX
HALLAZGOS: Pulmones adecuadamente insuflados. Pequeña opacidad nodular en el lobulo superior derecho, sin variaciones. Contornos hiliares y mediastínicos sin alteraciones. No se observa derrame pleural ni neumotórax. Silueta cardiaca de tamaño normal.